TC de tórax

Hallazgos:
Árbol traqueo-bronquial principal permeable. Pulmones adecuadamente insuflados, sin imágenes de condensación. Nódulo de 4 mm en el segmento superior del LID y otro de 3 mm adyacente, sin cambios. No han aparecido nuevos nódulos. Leve enfisema paraseptal apical bilateral. Bandas atelectásicas basales bilaterales. Superficies pleurales y pericardio sin alteraciones. Corazón de tamaño normal. Relación VD/VI < 1. Grandes vasos mediastínicos de trayecto y calibre normales. Defecto de llene endoluminal central en rama de arteria pulmonar para el lóbulo medio, no visible en tomografías previas. Ateromatosis aortica. No se observa linfonodos mediastínicos aumentados de tamaño. Esqueleto torácico sin lesiones traumáticas ni infiltrativas evidentes. Pequeña hernia hiatal por deslizamiento.

Impresión:
Tromboembolismo pulmonar del lóbulo medio, de aspecto reciente. Pequeños nódulos pulmonares de naturaleza indeterminada, sin cambios significativos. Leve enfisema pulmonar bilateral. Ateromatosis aórtica.